Informe de TC de tórax

Descripción de hallazgos:
Vía aérea principal permeable. No se observa focos de condensación ni nódulos de carácter sospechoso. Tampoco derrame pleural. Glándula tiroides aumentada de tamaño, con pequeños nódulos hipodensos. Grandes vasos mediastínicos permeables y de calibre normal. Catéter central izquierdo con extremo en vena cava superior. Corazón de tamaño normal. Leve cantidad de líquido pericárdico. No se observaron adenopatías. Sin lesiones óseas de carácter agresivo.

Impresión:
Bocio difuso. Mínimo derrame pericárdico.